Informe de TC de tórax
Hallazgos: Árbol traqueo-bronquial principal permeable. Moderado derrame pleural bilateral, mayor a izquierda. El derrame pleural izquierdo presenta algunos lóculos en la cisura mayor y aparente engrosamiento de la pleura parietal. Atelectasias subsegmentarias en los lóbulos inferiores. Corazón de tamaño normal. No se observa derrame pericárdico. Grandes vasos mediastínicos de trayecto y calibre normales. Catéter venoso yugular derecho con su extremo en la vena cava superior. No se observan linfonodos mediastínicos aumentados de tamaño. Esqueleto torácico sin alteraciones significativas. Contenido denso en la porción declive de la vesícula, que puede corresponder a barro biliar, colelitiasis o restos de medio de contraste.
Impresión diagnóstica: Moderado derrame pleural bilateral, mayor a izquierda, donde presenta loculación y aparente engrosamiento de la pleura parietal. Atelectasias subsegmentarias en los lóbulos inferiores.